Informe de TC de tórax
Hallazgos: Examen técnicamente adecuado, con opacificación apropiada de la arteria pulmonar y sus ramas. No se observa defectos de llenado en la circulación arterial pulmonar compatibles con trombos. Tronco de la arteria pulmonar de calibre normal, mide 27 mm de diámetro. Cámaras cardiacas de tamaño conservado, con relación VD/VI < 1. No se observa derrame pericárdico. Aorta y vena cava superior de calibre normal. Calcificaciones coronarias. Árbol traqueo-bronquial principal permeable. Traqueocele posterolateral derecho. Atelectasia parcial de los lóbulos inferiores y língula. No se observan nódulos. Leve derrame pleural bilateral, mayor a derecha. No se observan linfonodos mediastínicos aumentados de tamaño. Esqueleto torácico sin lesiones de aspecto agresivo. Lesión ovalada bien delimitada con densidad de tejido adiposo en la pared torácica por debajo de la musculatura subescapular derecha, mide 62 x 20 mm en el plano axial. Mínimo neumoperitoneo y burbujas de gas en el lecho vesicular, posiblemente en contexto postquirúrgico reciente. Medio de contraste en el lumen del colon.
Impresión: Examen sin evidencias de tromboembolismo pulmonar. Atelectasia parcial de lóbulos inferiores y língula. Leve derrame pleural bilateral. Lesión de estirpe lipomatoso subescapular derecha, puede corresponder a lipoma. Mínimo neumoperitoneo.